Hallazgos:
Raíz aórtica de morfología tricúspide, arterias coronarias de origen convencional y dominancia derecha, permeables en segmento proximales. Presentan calcificaciones de los tres vasos. Aorta ascendente con moderado ateroma por placas parcialmente calcificadas especialmente en cara posterior. Arco aórtico presenta secuencia convencional del origen de los troncos supraaórticos, con moderado ateroma. A aproximadamente 15 mm del origen de la subclavia izquierda hay ulceración de la íntima que mide 8 mm, y da origen a un pseudo aneurisma casi completamente trombosado, cuyos diámetros son de 46 x 42 por 31 mm, lo que representa crecimiento con respecto a estudio previo. Aorta descendente torácica con ateroma calcificado severo, tortuosa, sin aneurismas. Arteria pulmonar de calibre normal, permeable. Corazón de tamaño conservado. Pericardio fino y sin derrame. Diámetros de la aorta torácica: Anillo: 22 mm. Senos: 38 mm. Unión seno tubular: 34 mm. Aorta ascendente: 43 mm. Arco aórtico: 36 mm. Diámetro de la aorta entre el origen de la subclavia izquierda y el origen del seudoaneurisma: 33 por 27 mm. Diámetro a nivel de la unión toracoabdominal: 27 mm. No hay adenopatías mediastínicas. Tráquea y bronquios principales permeables, pulmones insuflados, sin imágenes de condensación ni nódulos sospechosos.

Impresión diagnóstica:
Control de seudoaneurisma del itsmo aórtico, que ha aumentado de tamaño significativamente al comparar con estudio previo. Acentuada ateromatosis aortocoronaria. Dilatación de aorta ascendente con diámetro máximo 43 mm, lo que representa mínimo crecimiento con respecto a estudio previo.